Informe de TC de tórax

Descripción de hallazgos:
Tráquea y bronquios permeables. No se observan focos de condensación. Pequeños nódulos en los lóbulos superiores de contornos parcialmente definidos, el mayor de ellos en el lóbulo superior izquierdo de 6 mm (imagen 65). Banda atelectásica subsegmentaria basal derecha. Superficies pleurales normales. Grandes vasos y corazón de tamaño normal. Placas de ateroma en la pared aórtica. Linfonodos hiliares y mediastínicos normales. Hernia diafragmática anterior (Morgagni) con contenido adiposo. Glándula tiroidea aumentada difusamente volumen. Estructura ósea sin lesiones destructivas o infiltrativas.

Impresión diagnóstica:
Pequeños nódulos pulmonares inespecíficos, que pudieran ser de origen inflamatorio.